TOMOGRAFÍA COMPUTADA DE TÓRAX

HALLAZGOS:
Se logra adecuado contraste a nivel de arteria pulmonar y ramas segmentarias. No se observan defectos de llene sugerentes de trombos. Arteria pulmonar a nivel de la bifurcación de calibre normal, mide 23 mm. Restantes vasos mediastínicos de trayecto y calibre normales. Cámaras cardiacas de tamaño normal, sin desviación de septo y con relación VD/VI menor a 1. Árbol tráqueo-bronquial principal permeable. Pulmones bien insuflados, sin imágenes de condensación. Pequeño nódulo subsólido de 3 mm en el segmento anterior del LSD. Reticulado subpleural en segmentos posteriores de ambos lóbulos inferiores, probablemente secundario a hipoventilación. No se observa derrame pleural. No se observan adenopatías mediastínicas, hiliares ni parietales.

IMPRESIÓN:
Examen negativo para tromboembolismo pulmonar. Pequeño nódulo pulmonar derecho de naturaleza indeterminada.